ANTECEDENTES CLÍNICOS:
Neoplasia testicular operado.

HALLAZGOS:
Vía aérea permeable. Parénquima sin focos de condensación ni nódulos sospechosos. Superficies pleurales normales. Aorta de trayecto y calibre conservado. Arteria pulmonar de calibre normal. Corazón de tamaño normal. Linfonodos hiliares y mediastínicos sin alteraciones. Estructura ósea sin lesiones.

IMPRESIÓN:
Sin evidencia diseminación torácica.